HALLAZGOS: Árbol tráqueo-bronquial principal permeable. Pequeño engrosamiento nodular en la pared anterior de la tráquea proximal, de 6 mm de diámetro y con calcio en su espesor. Grandes vasos mediastínicos de trayecto y calibre normal. Escasas placas calcificadas en las paredes aorticas. Pulmones bien insuflados, sin imágenes de fibrosis. Pequeños nodulos de naturaleza indeterminada bilaterales (imagen 42 LSD, imagen 136 LID, imagen 97 lingula, imagen 72 LII), no mayores de 4 mm. No se observa derrame pleural. No se observa linfonodos mediastínicos aumentados de tamaño. Corazón de tamaño normal.
IMPRESIÓN: Sin evidencias de fibrosis pulmonar. Pequeños nodulos pulmonares de naturaleza indeterminada.